TC de tórax
Descripción de hallazgos: Árbol traqueo bronquial principal permeable. Desviación de la tráquea a derecha, con deformidad a nivel de la carina. Engrosamiento de las paredes bronquiales, con áreas de impactación mucosa bilateral. Pulmones sin imágenes de condensación ni nódulos sospechosos. Atelectasia completa del lóbulo superior derecho, asociado a bronquiectasias cilíndricas, con contenido hipodenso en su lumen y algunas calcificaciones puntiformes. Opacidades peribronquiolares en el segmento basal anterior del lóbulo inferior derecho. Moderado enfisema pulmonar de predominio centrolobulillar. Bullas en el lóbulo inferior derecho de 17 mm y 45 mm. No se observa derrame pleural. Bandas parenquimatosas y retracción pleural basal derecha. No se observa derrame pericárdico. Corazón de tamaño normal. Ateromatosis cálcica de arterias coronarias. Grandes vasos mediastínicos de trayecto y calibre normales. Ateromatosis cálcica de la raíz aórtica, arco aórtico y aorta descendente. No se observa linfonodos mediastínicos aumentados de tamaño. Esqueleto torácico sin lesiones traumáticas ni destructivas.
Impresión: Atelectasia cicatricial del lóbulo superior derecho, posiblemente secuelar post TBC. Opacidades peribronquiolares en el lóbulo inferior derecho, de aspecto inflamatorio. Moderado enfisema pulmonar. Ateromatosis cálcica aortocoronaria.